Hallazgos: Artefacto de movimiento en hipoinsuflación que limitan parcialmente el estudio. Vía aérea central permeable. Foco de condensación en el segmento superior del lóbulo inferior izquierdo. También se identifican otros focos de relleno alveolar en menor cuantía en los segmentos basal posterior y basal lateral del LII y posible en el segmento basal posterior del LID. Tenue opacidad en vidrio esmerilado del restante parénquima pulmonar, que puede estar en contexto de hipoinsuflación. Atelectasia lineal del lóbulo inferior derecho. No se observa nódulos de carácter sospechoso. No se observa derrame pleural. Corazón de tamaño normal. Pericardio fino. Grandes vasos mediastínicos de trayecto y calibre normales. No se observa adenopatías mediastínicas ni hiliares. No se identifica lesiones óseas traumáticas ni destructivas en el esqueleto torácico.
Impresión: Foco de condensación en lóbulo inferior izquierdo y de relleno alveolar bibasal.de predominio a izquierda de aspecto infeccioso. Dado antecedentes considerar etiología aspirativa.